Tomografía computada de tórax

Hallazgos:
Parénquima pulmonar adecuadamente expandido. Tráquea y bronquios principales permeables. El segmento apical posterior del lóbulo superior derecho presenta una atelectasia de aspecto cicatricial, con dilataciones bronquiales en su espesor que determinan desviación ipsilateral de la tráquea a ese nivel y disminución de volumen del lóbulo superior derecho. De la misma manera se observan atelectasia cicatricial de el segmento lingular superior a izquierda y del segmento medial del lóbulo inferior derecho. No se identifican focos de condensación ni de nódulos de aspecto sospechoso. Tampoco hay presencia de derrame pleural. Grandes vasos mediastínicos de calibre y trayecto conservado. Leve ateromatosis del cayado aórtico. Corazón de tamaño conservado. Calcificaciones en el territorio coronario de la DA. No se identifican adenopatías mediastínicas. Tampoco hay lesiones suprarrenales. Esqueleto torácico sin lesiones óseas traumáticas ni destructivas.

Impresión:
Atelectasias cicatriciales apicales derechas, del segmento lingular superior y del segmento medial del lóbulo inferior derecho con bronuquiectasias cilíndricas no complicadas probablemente secuelas de TBC. No se identifican focos de condensación actual. Ateromatosis aortocoronaria.